Tomografía computada de tórax

Descripción de hallazgos:
Tráquea y bronquios principales permeables. No se observa foco de condensación. Leve enfisema paraseptal. Nódulo con atenuación en vidrio esmerilado de 7 mm en el lóbulo superior derecho (imagen 109), sin cambios. No se observa otros nódulos mayores 4 mm. Pleura y pericardio sin alteraciones. Corazón de tamaño normal. Grandes vasos mediastínicos de trayecto normales. Ateromatosis aortocoronaria y de ramas supraaórticas. Aumento de calibre la arteria pulmonar izquierda, mide hasta 24 mm previo a su bifurcación, sin cambios significativos. El tronco de la arteria pulmonar es de calibre normal. Linfonodos hiliares derechos de hasta 8 mm, sin cambios. No se identifica linfonodos mediastínicos mayores de 10 mm. Catéter venoso central subclavio izquierdo con extremo distal en vena innominada. No se observa lesiones óseas destructivas. Hernias de Bochdalek bilateral con contenido adiposo.

Impresión:
Nódulo pulmonar subsólido derecho sin cambios. Leve enfisema pulmonar. Ateromatosis aortocoronaria y de ramas supraaórticas.